TC de tórax

Hallazgos:
Cambios de mastectomía izquierda. Árbol tráqueo-bronquial principal permeable. Bronquiectasias en la língula y lóbulo inferior derecho, con impactaciones mucosas. Han desaparecido las opacidades centrolobulillares basales derechas descritas en estudio previo. No han aparecido nuevos focos de condensación. No se observa nódulos de aspecto sospechoso. Lóbulo de la vena ácigos, como variante anatómica. Superficies pleurales y pericardio sin alteraciones. Corazón de tamaño normal. Grandes vasos mediastínicos de trayecto y calibre normales. Colaterales venosas en la pared torácica anterior. No se observa linfonodos mediastínicos aumentados de tamaño. Algunos linfonodos hiliares de hasta 7 mm. Esqueleto torácico sin lesiones de aspecto destructivo. Pequeño nódulo en el plano dermo-epidérmico de la región axilar derecha, de 10 mm, inespecífico, sin cambios.

Impresión:
Bronquiectasias en língula y lóbulo inferior derecho. Sin evidencia de diseminación secundaria.